Informe de TC de tórax

Hallazgos:
Árbol traqueo-bronquial principal permeable. Vidrio esmerilado en parches, de distribución predominantemente posterior y periférica, con compromiso de todos los lóbulos, se acompaña de algunas condensaciones periféricas a derecha y en el lóbulo inferior izquierdo y bandas subpleurales. Superficies pleurales y pericardio sin alteraciones. Corazón de tamaño normal. Calcificaciones de arterias coronarias y de la aorta. Grandes vasos mediastínicos de trayecto y calibre normales. No se observan linfonodos mediastínicos aumentados de tamaño. Cambios degenerativos a nivel de la columna dorsal. Nódulo tiroideo derecho. Páncreas atrófico, con calcificaciones gruesas en cuerpo y cola que siguen el trayecto del conducto pancreático. Nódulo suprarrenal derecho de 16 mm.

Impresión:
Hallazgos compatibles con patrón típico de neumonía por COVID 19. Ateromatosis aortocoronaria. Nódulo tiroideo derecho. Signos de pancreatitis crónica. Nódulo suprarrenal derecho.